Descripción de hallazgos: Solicitado sin contraste por medico tratante. Tráquea permeable. Bronquio principal derecho y bronquio interlobar disminuido de calibre secundario a una masa ubicada centralmente en lóbulo inferior derecho, que mide 55 x 54 x 36 en sus diámetros longitudinal, transversal y anteroposterior respectivamente, y compromete hasta menos de 1 cm de la carina. Bronquio del segmento superior del lóbulo inferior ocluido. Obliteración de los planos adiposos mediastinicos adyacentes a la masa, posiblemente por invasión. Desplazamiento del esófago a la izquierda. Pulmones bien insuflados, con escaso enfisema. Patrón reticular con algunas bronquiectasias y enfisema paraseptal en la periferia de segmento apical y ápico posterior. Grandes vasos mediastínicos de trayecto y calibre normal. La aorta ascedente mide 30 mm y la descendente 21 mm. Ateromatosis aórtica. El tronco de la arteria pulmonar mide 24 mm. No se observa derrame pleural. Aumento del tamaño de linfonodos paratraqueales derechas y aortopulmonares hasta 10 mm. Corazón de tamaño normal. Suprarenales normales.
Impresión: Masa central del lóbulo inferior derecho que compromete bronquio principal derecho, con aparente invasión mediastínica. Adenopatías mediastínicas. Bronquiectasias y enfisema paraseptal sugerentes de fibrosis. Ateromatosis aórtica.